Tomografía computada de tórax

Hallazgos:
Examen técnicamente suficiente, con buena opacificación de la arteria pulmonar y sus ramas. No se observa defectos de llene sugerentes de trombos. Tronco de la arteria pulmonar mide 24 mm. Grandes vasos mediastínicos de trayecto y calibre normal. Cámaras cardíacas de tamaño conservado con relación VD/VI < a 1. No se observa derrame pericárdico. Adenopatía paratraqueal derecha de 11 mm con hilio graso conservado. Superficies pleurales sin alteraciones. Vía aérea central permeable. No se observa focos de condensación ni de vidrio esmerilado. Tampoco se identifican nódulos sospechosos. Disminución de la densidad hepática. Cuerpo extraño de densidad metálica redondeado de 11 mm en musculatura paravertebral izquierda a la altura de L1, sin cambios inflamatorios adyacentes. No se observa lesiones óseas de aspecto agresivo.

Impresión diagnóstica:
Sin evidencia de tromboembolismo pulmonar ni neumonía. Adenopatía paratraqueal aislada, de aspecto reactivo. Esteatosis hepática. Cuerpo extraño de densidad metálica en musculatura paravertebral lumbar izquierda.